Hallazgos:
Examen técnicamente adecuado, con buena opacificación del tronco arterial pulmonar y sus ramas. Defecto de llene de ambas arterias pulmonares y ramas lobares y segmentarias de ambos pulmones, asociado a aumento de calibre de los vasos comprometidos. El tronco arteria pulmonar mide 25 mm. Corazón de tamaño normal, con relación VD / VI mayor a 1. Pericardio fino. Grandes vasos mediastínicos de trayecto calibre normal. Ateromatosis aórtica y de vasos supraaórticos. Superficie pleural sin alteraciones. No se observan linfonodos mediastínicos ni hiliares mayores de 10 mm. Tráquea y bronquios principales permeables. No se observan focos de condensación pulmonar. Tampoco nódulos pulmonares sospechosos. No se observan lesiones óseas de aspecto agresivo.

Impresión:
Tromboembolismo pulmonar bilateral de aspecto reciente, con signos de sobrecarga del ventriculo derecho. Ateromatosis aórtica.